TC de tórax
Descripción de hallazgos: Vía aérea principal permeable. Engrosamiento difuso de las paredes bronquiales, con algunas impactaciones mucosas la vía distal. Pequeño foco condensación y atelectasia del segmento medial del lóbulo medio, se acompaña de dilataciones bronquiales cilíndricas y algunas densidades centrolobulillares mal definidas en el mismo lóbulo y, en menor medida, en el segmento basal medial del lóbulo inferior derecho, que también presenta leve disminución de volumen. Bandas atelectásicas bibasales. No se observa nódulos pulmonares de carácter sospechoso. No se identifica derrame pleural. Grandes vasos mediastínicos permeables y de calibre conservado. Corazón de tamaño normal. Calcificaciones en arterias coronarias. No se observa derrame pericárdico. No se identifica adenopatías. Pequeño nódulo hipodenso tiroideo derecho. Esqueleto torácico sin lesiones destructivas.
Impresión: Pequeño foco de condensación y atelectasia del lóbulo medio y signos inflamatorios bronquiales bilaterales. Calcificaciones coronarias.